TC DE TÓRAX
HALLAZGOS: Árbol traqueo-bronquial principal permeable. Pulmones sin imágenes de condensación. En particular, no se aprecian cambios significativos de los pequeños nódulos de hasta 3 mm visibles en el estudio previo. No han aparecido nuevos nódulos. Superficies pleurales y pericardio sin alteraciones. Corazón de tamaño normal. Grandes vasos mediastínicos de trayecto y calibre normales. No se observa linfonodos mediastínicos aumentados de tamaño. Esqueleto torácico sin lesiones traumáticas ni infiltrativas evidentes. Escasos cambios degenerativos, sin cambios significativos. Reservorio de quimioterapia en región pectoral izquierda, con extremo distal en vena innominada. Leve aumento difuso de tamaño de la glándula tiroides, con pequeños nódulos hipodensos tiroideos bilaterales. Discreto aumento de grosor de la pared del esófago proximal, , inespecífico, puede ser de origen inflamatorio.
IMPRESIÓN: Estudio sin cambios significativos respecto al estudio previo.